Hallazgos:
Vía aérea central principal permeable. No se identifican focos de condensación ni nódulos pulmonares sospechosos. Bandas atelectásicas en ambas bases pulmonares, que disminuyen parcialmente con el prono. Corazón de tamaño normal. Superficies pleurales y pericardio sin alteraciones. Grandes vasos mediastínicos de calibre y trayecto conservados. No identifico adenopatías mediastínicas ni axilares. Esqueleto torácico sin lesiones agresivas evidentes.

Impresión diagnóstica:
Estudio sin evidencia de diseminación torácica de primario conocido.